TOMOGRAFÍA COMPUTADA DE TÓRAX
HALLAZGOS: Árbol traqueo-bronquial principal permeable, tráquea desviada a derecha. Pulmones disminuidos de volumen, especialmente el lóbulo superior derecho. Compromiso pulmonar difuso caracterizado por vidrio esmerilado con engrosamiento septal asociado a bronquiectasias y bronquiolectasias por tracción, asimétrico, bilateral, homogéneo, con predominancia bibasal y en lóbulo superior derecho. Este compromiso se acompaña focos de condensación de predominio periférico y mayores en los lóbulos superiores, asociadas a leve engrosamiento e irregularidad pleural. No se observa nódulos sospechosos. No se observa derrame pleural ni pericárdico. Corazón de tamaño levemente aumentado, por crecimiento de la aurícula izquierda. Calcificaciones coronarias. Grandes vasos mediastínicos de trayecto y calibre normal. Calcificaciones en las paredes aorticas y carótidas. No se observa linfonodos mediastínicos de tamaño aumentado, hay algunos linfonodos mediastínicos de leve mayor densidad. Acuñamiento de cuerpos vertebrales a nivel dorsales medios e inferiores y lumbares superiores. Esqueleto torácico sin lesiones óseas destructivas.
IMPRESIÓN: Enfermedad pulmonar difusa fibrosante, que puede corresponder a fibroelastosis pleuropulmonar asociada a NSIP fibrosa. Ateromatosis aortica y coronaria. Adenopatías mediastínicas. Acuñamientos vertebrales multisegmentarios.